TC DE TÓRAX
DESCRIPCIÓN DE HALLAZGOS: Arbol tráqueo bronquial principal permeable. Pulmones parcialmente insuflados. No se observan imágenes de condensación. Compromiso pulmonar difuso de predominio basal y subpleural, con patrón reticular asociado a vidrio esmerilado y bronquiectasias bronquioloectasias de tracción en ambas bases pulmonares, sin panal. Nódulo calcificado basal derecho de 4 mm. No hay otros nódulos pulmonares mayores a 4 mm. No se observa derrame pleural. Leve derrame pericárdico. Corazón de tamaño normal. Grandes vasos mediastínicos de trayecto y calibre normal. El tronco de la arteria pulmonar mide 33 mm, la aorta descendente 35 mm y la aorta descendente 24 mm. Calcificaciones parietales a nivel del arco aórtico. Se observa linfonodos mediastínicos a nivel del arco aórtico y paratraqueal inferior derecho, de hasta 10 mm en su diámetro menor. Esqueleto torácico sin lesiones significativas. Se observa esófago dilatado, principalmente en su tercio más distal con abundante contenido líquido en su interior. Edema generalizado.
IMPRESIÓN: Enfermedad pulmonar difusa fibrosa de patrón no consistente con UIP, con las características de un compromiso pulmonar secundario a enfermedad de base. Dilatación esofágica. Ateromatosis calcificada del arco aórtico. Leve derrame pericárdico.